Hallazgos:
Arbol tráqueo bronquial principal permeable. Condensación atelectásica de segmentos basales de ambos lóbulos inferiores. Derrame pleural bilateral, mayor a derecha. Fracturas de el segundo al octavo arcos costales anteriores derechos, en relación a los focos de fractura hay importante aumento de volumen de partes blandas extrapleurales tanto intra como extra torácica, en el espesor de las cuales se ve algunas burbujas (biopsia reciente), y calcificaciones lineales. Cerclaje de alambre esternal y clips de cirugía de re-vascularización miocárdica. Aumento difuso de tamaño de la silueta cardíaca. Tronco de la arteria pulmonar aumentado de calibre hasta 4.4 cm. compatible con hipertensión pulmonar. Linfonodos mediastínicos aumentados de tamaño en ubicación paratraqueal inferior y auto-pulmonar. No se observa neumotórax. Vía venosa central derecha con extremo distal en vena cava superior.